HALLAZGOS:
Vía aérea principal permeable, con algunas imágenes nodulares en la pared de la tráquea, posiblemente secreciones. Leve engrosamiento bilateral de las paredes bronquiales. No se observa focos de condensación. Pequeños focos de opacidad en vidrio esmerilado en segmentos basales posteriores de los lóbulos inferiores y peribroncovascular en el segmento basal lateral del lóbulo inferior izquierdo. No se observa nódulos pulmonares mayores de 3 mm. No se observa derrame pleural. Superficies pleurales lisas. Grandes vasos mediastínicos de trayecto y calibre conservados, con placas de ateroma calcificadas parietales aórticas. Corazón de tamaño conservado. Extensas calcificaciones en arterias coronarias. Linfonodos mediastínicos de tamaño normal. Esqueleto torácico sin lesiones destructivas. Fractura costal de aspecto antiguo del 6° arco costal izquierdo. Pequeños focos escleróticos en 7mo arco costal anterior derecho y 10mo arco posterior izquierdo, posiblemente foco de enostosis.

IMPRESIÓN DIAGNÓSTICA:
Examen sin evidencias de diseminación secundaria. Pequeños focos en vidrio esmerilado en los lóbulos inferiores, posiblemente de naturaleza inflamatoria. Ateromatosis cálcica aórtica y de arterias coronarias.